Hallazgos:
Árbol tráqueo bronquial permeable. No se identifican imágenes de condensación, ni nódulos mayores de 4 mm. Pequeña banda atelectásica subsegmentaria basal derecha. Superficie pleural y pericárdica. Corazón de tamaño normal. Tronco de la arteria pulmonar de calibre normal. Grandes vasos mediastínicos de trayecto y calibre conservado. No se identifican linfonodos mediastínicos aumentados de tamaño. Tejido tímico de características normales para la edad. No se identifican lesiones óseas traumáticas ni destructivas. Esternón inclinado. Indice de Haller de 2,2 (VN: hasta 2,5). Lesión hepática nodular de 30 mm de diámetro en el lóbulo izquierdo que realza en fase arterial.

Impresión diagnóstica:
Lesión focal hepática hipervascular. Se sugiere caracterizar con RM.